Descripción de hallazgos: Vía aérea central permeable. En el segmento lateral del lóbulo medio persiste nódulo pulmonar ya descrito en estudios previos, sin variación. No observo otros nódulos pulmonares. No hay derrame pleural ni pericárdico. Banda atelectásica del segmento lingular inferior. Aorta torácica y arteria pulmonar de calibre y trayecto normal. Corazón de tamaño normal. No hay alteraciones pericárdicas. No hay adenopatías axilares ni supraclaviculares. Cambios postquirúrgicos de aspecto cicatricial en la región dorsal derecha. En relación a esta área no se observa evidencias tomográficas de recidiva.
Impresión diagnóstica: Nódulo benigno del lóbulo medio.